TC de tórax

Hallazgos:
Vía aérea principal permeable. No se observa focos de condensación ni nódulos pulmonares sospechosos. No se observa derrame pleural. Grandes vasos mediastínicos permeables y de calibre normal. Corazón de tamaño conservado. Linfonodos retrocrurales aumentados de tamaño, mayor a izquierda, que se extienden desde el retroperitoneo. Restantes linfonodos del mediastino de tamaño normal. No se observa adenopatías axilares. Esqueleto torácico sin lesiones destructivas.

Impresión diagnóstica:
Adenopatías retrocrurales.